TC DE TÓRAX
HALLAZGOS: Vía aérea principal permeable. No se observan focos de condensación. Bandas atelectásicas en el lóbulo medio y língula. Algunos nódulos pulmonares bilaterales, el mayor de 5 mm en el segmento basal posterior del lóbulo inferior izquierdo. No se observa derrame pleural ni neumotórax. Grandes vasos mediastínicos de calibre normal. Corazón de tamaño normal. Linfonodos mediastínicos de tamaño normal. Disminución difusa de la densidad del hígado. Pequeño nódulo suprarrenal derecho de 12 mm.
IMPRESIÓN: Nódulos pulmonares bilaterales de naturaleza indeterminada. Esteatosis hepática difusa. Pequeño nódulo suprarrenal derecho.